Informe de TC de tórax

Descripción de hallazgos:
Árbol tráqueo-bronquial principal permeable. Grandes vasos mediastínicos de trayecto y calibre normal. Arteria pulmonar mide 28 mm. Pulmones bien insuflados, sin imágenes de condensación .Nódulo calcificado de 4 mm en segmento basal posterior izquierdo. Bula paraepicárdica en segmento inferior de la língula, de 43 mm de eje mayor. No se observa derrame pleural. No se observa linfonodos mediastínicos aumentados de tamaño. Corazón de tamaño normal.

Impresión:
Bula en segmento lingular inferior.